TOMOGRAFÍA COMPUTADA DE TÓRAX

HALLAZGOS:
Árbol tráqueo-bronquial principal permeable. No se identifican focos de condensación. Nódulo de 3,5 mm en el lóbulo inferior derecho (imagen 165), ya presente en estudio previo, sin cambios. No se observa derrame pleural. Corazón de tamaño normal. Pericardio sin alteraciones. Grandes vasos mediastínicos de trayecto y calibre conservado. Reservorio de quimioterapia en región pectoral izquierda cuyo extremo distal se ubica en la confluencia yugulo-subclavia. Defecto de llene en el interior en el tronco venoso braquiocefálico izquierdo, con aspecto de un trombo, parcialmente obstructiva. No se identifican adenopatías mediastínicas. No se observan lesiones óseas traumáticas en el esqueleto óseo torácico. Foco esclerótico de 7 mm en segundo cuerpo lumbar.

IMPRESIÓN:
Nódulo pulmonar derecho, sin cambios respecto a estudio previo, de naturaleza indeterminada. Foco esclerótico lumbar bajo, puede corresponder dentro de sus alternativas a un foco de enostosis. Trombosis parcial del tronco venoso braquiocefálico izquierdo.